INFORME DE TC DE TÓRAX
DESCRIPCIÓN DE HALLAZGOS: Árbol traqueo bronquial principal permeable. No se observan focos de condensación. No se observan nódulos de aspecto sospechoso. Corazón de tamaño normal. No observo engrosamiento ni derrame pericárdico. No se observa engrosamiento ni derrame pleural. Grandes vasos mediastínicos de trayecto y calibre normal. Ateromatosis no calcificada de la aorta descendente. No se observan linfonodos mediastínicos o hiliares aumentados de tamaño. Esqueleto torácico sin lesión ósea traumática ni destructiva. Catéter de reservorio pectoral derecho con su extremo distal en vena cava superior.
IMPRESIÓN DIAGNÓSTICA: Control de cáncer anal tratado, sin evidencia de diseminación torácica.